TOMOGRAFÍA COMPUTADA DE TÓRAX

HALLAZGOS:
Árbol traqueobronquial principal permeable, No se observan focos de condensación ni nódulos sospechosos. Banda atelectásica subsegmentaria lingular inferior. Superficies pleurales y pericardio sin alteraciones. Corazón de tamaño normal. Grandes vasos mediastínicos de trayecto y calibre normal. No se observan linfonodos mayores de 10 mm. Nódulo tiroideo derecho. Esqueleto torácico sin lesiones de aspecto infiltrativo.

IMPRESIÓN:
Nódulo tiroideo derecho.